Tomografía computada de tórax
Descripción de hallazgos: Se logra adecuado contraste a nivel de arteria pulmonar y sus ramas segmentarias. No se identifican defectos de llene endoluminales compatibles con trombos. Arteria pulmonar de calibre aumentado, mide hasta 32 mm de diámetro maximo. La relación ventrículo derecho - ventrículo izquierdo es menor a 1 y no se observa desviación del tabique interventricular hacia la izquierda. Aorta toráxica, troncos arteriales supra aorticos y arteria pulmonar de calibre normales y permeables. Aorta toracica elongada, con calcificaciones parietales. Corazón aumentado de tamaño, sin derrame pericardico. Árbol tráqueo-bronquial principal de calibre normal y permeable. Adenopatias mediastínicas de hasta 18 mm, de distribucion peritraqueales, periaorticas e hiliar derecha. En hilio derecho tambien se observa una adenopatia calcificada que puede ser secuelar de tbc antigua. Masa en segmento apical del lóbulo superior derecho de 3,7 x 3,5 cm., con densidad de partes blandas, realce heterogeneo tras la administración de contraste, contacta intimamente pleura mediastinica adyacente, no hay invasión a los vasos mediastinicos, contornos espiculados. Leve derrame pleural bibasal. Incidentalmente se identifica cálculo calcificado en vesícula biliar de 7 mm.
Impresión diagnóstica: Examen sin evidencias de tromboembolismo pulmonar ni diseccion aórtica. Masa pulmonar de segmento apical del lóbulo superior derecho de aspecto neoplasico, asociado a adenopatias mediastínicas. Leve derrame pleural bibasal. Cardiomegalia, con diámetro de tronco de arteria pulmonar aumentado, que puede estar en contexto de hipertensión pulmonar. Enfermedad ateromatosa calcica de aorta toracica. Colelitiasis.